TC de tórax
Hallazgos: Arbol traqueo-bronquial principal permeable. No se observan focos de condensación. Extensas opacidades mal delimitadas en vidrio esmerilado bilaterales predominantemente perihiliares. Patrón de atenuación en mosaico pulmonar bilateral. Nódulo de 6 mm a nivel del segmento anterior del lóbulo superior derecho. Discreto engrosamiento septal apical y basal periférico bilateral. Superficies pleurales sin alteraciones. No se observa derrame pleural. Derrame pericárdico leve a moderado, con bolsillo mayor de 10 mm. Corazón de tamaño normal. Calcificaciones de arterias coronarias. Hipodensidad marcada de la densidad de la sangre que sugiere anemia. El tronco de la arteria pulmonar mide 32 mm. El resto de los grandes vasos mediastínicos se observa de trayecto y calibre normales. Placas de ateromas calcificadas a nivel de aorta y troncos supraaórticos. No se observan linfonodos mediastínicos aumentados de tamaño. Esqueleto torácico con osteoesclerosis difusa, sin lesiones óseas de aspecto agresivo. Severa esplenomegalia.
Impresión: Opacidades en vidrio esmerilado bilaterales que sugieren hemorragia alveolar o infección. Considerar germen oportunista. Derrame pericárdico de leve cuantía. Nódulo pulmonar derecho de naturaleza indeterminada, se sugiere controlar. Aumento de calibre de la arteria pulmonar. Ateromatosis aortocoronaria. Osteoesclerosis difusa concordante con enfermedad de base.